Tomografía computada de tórax

Descripción de hallazgos:
Árbol traqueo-bronquial principal permeable. Pulmones sin imágenes de condensación. Nódulo sólido de 4 mm en el segmento lateral del lóbulo inferior izquierdo (imagen 189) y dos nódulos de 3 mm en el LSI (imagen 67 y 132). Superficies pleurales y pericardio sin alteraciones. Corazón de tamaño normal. Grandes vasos mediastínicos de trayecto y calibre normales. No se observan linfonodos mediastínicos aumentados de tamaño. Masa sólida axilar izquierda de 63 x 57 mm, levemente heterogénea con uso de contraste endovenoso y que capta medio de contraste. Adenopatías axilares izquierdas, de hasta 27 mm. Esqueleto torácico sin lesiones traumáticas ni infiltrativas evidentes.

Impresión:
Pequeños nódulos pulmonares izquierdos, inespecíficos. Masa sólida axilar izquierda y adenopatías axilares. Se sugiere evaluación histológica.